Tomografía computada de tórax

Hallazgos:
La colección mediastínica no se ha reproducido. Se ha retirado tubo de drenaje pleural derecho. Persiste leve derrame principalmente en la región posterior del hemitórax derecho. En el hemitórax izquierdo no se observan alteraciones. No se observan focos de condensación. Grandes vasos y corazón sin variaciones. No se observan adenopatías hiliares o mediastínicas.

Impresión diagnóstica:
Disminución del derrame pleural al comparar con estudio previo. No se observan signos de un absceso mediastínico actual.